Hallazgos: Árbol tráqueo-bronquial principal permeable. Grandes vasos mediastínicos de trayecto y calibre normal. Tronco de calibre normal, mide 27mm. Pulmones bien insuflados, sin imágenes de condensación. Nódulo de 3 mm en el segmento posterior del LSD. No se observa derrame pleural. Corazón de tamaño normal. No se observa derrame pericárdico. Adenopatías periaorticas, paracardicas y subcarinales, de hasta 14mm. Algunas adenopatías retrocrurales. Conglomerado de adenopatías en la región cervical anterior izquierda, de aproximadamente 5 x 3 cm.
Impresión: Adenopatías mediastínicas, cervicales y retrocrurales. Nódulo del segmento posterior del LSD, de naturaleza indeterminada.